INFORME DE TC DE TÓRAX

HALLAZGOS:
Vía aérea principal permeable. No se observa focos de condensación. Pequeño nódulo de 3 mm en el segmento basal lateral del lóbulo inferior derecho (imagen 107). Leve enfisema paraseptal. Tenues densidades micronodulares centrolobulillares mal definidas en los lóbulos superiores, posiblemente en relación con hábito tabáquico. No se observa derrame pleural. Superficies pleurales sin alteraciones. Grandes vasos mediastínicos permeables y de calibre normal. Corazón de tamaño normal. No se observa derrame pericárdico. Linfonodos mediastínicos de tamaño normal. Esqueleto torácico sin lesiones destructivas.

IMPRESIÓN DIAGNÓSTICA:
Pequeño nódulo pulmonar derecho de naturaleza indeterminada. Leve enfisema pulmonar.